HALLAZGOS: Árbol traqueobronquial principal permeable. Leve engrosamiento difuso de las paredes bronquiales. Pulmones adecuadamente insuflados, sin imágenes de condensación. Se observa la presencia de algunos nódulos paracisurales con el aspecto de linfonodos intrapulmonares y al menos dos nódulos calcificados, benignos. Nódulo subpleural basal derecho de 5 mm. (imagen 237) Escasas imágenes de enfisema. Corazón de tamaño normal. Pericardio sin alteraciones. Aorta y grandes vasos mediastínicos de calibre y trayecto conservados. Pequeñas placas ateromatosas calcificadas en arco aórtico y arteria subclavia izquierda. No se observan linfonodos mediastínicos aumentados de tamaño. Se identifican algunos linfonodos paratraqueales calcificados. En cortes visibles del abdomen se observan numerosos quistes hepáticos, de aspecto simple, el tamaño de tamaño de hasta 23 mm. Quiste simple renal izquierdo de 65 mm.
IMPRESIÓN: Leve enfisema pulmonar. Nódulo subpleural basal derecho inespecífico.. Quistes hepáticos y renal izquierdo. Leve ateromatosis aórtica.